Informe de TC de tórax
Hallazgos: Vía aérea principal permeable. Tubo traqueal a 47 mm de la carina. Han aumentado de densidad y extensión los focos de relleno alveolar bilaterales, especialmente en los lóbulos inferiores. Persisten también las opacidades en vidrio esmerilado asociadas a engrosamiento septal de distribución parcheada de los lóbulos superiores y lóbulo medio. Derrame pleural laminar izquierdo. No se observa neumotórax. Grandes vasos mediastínicos permeables y de calibre conservado. Corazón de tamaño normal. Linfonodos mediastínicos menores de 10 mm. Tubo pleural derecho con extremo distal en la región lateral del lóbulo superior. Catéter central derecho con extremo distal en vena cava superior. Sonda enteral avanzada a abdomen. Esqueleto torácico sin lesiones destructivas.
Impresión: Aumento del compromiso alveolar multifocal. Derrame pleural laminar izquierdo.